TC de tórax
Hallazgos: Linea venosa en vena cava superior. Tubo endotraqueal en posición adecuada. Tubo de drenaje pleural en el vértice del la cavidad pleural derecha. Sonda transesofagica con su extremo distal en estómago. Árbol tráqueo-bronquial principal permeable. Grandes vasos mediastínicos de trayecto y calibre normal. No se observa colecciones mediastínicas. Derrame pleural laminar bilateral. Pequeño neumotorax apical derecha, paramediastínico. Pulmones bien insuflados, sin sombras de condensación. Corazón de tamaño normal.